Hallazgos:
Examen técnicamente adecuado, con buena opacificación de la arteria pulmonar y sus ramas. No se observa defectos de llene en el árbol arterial pulmonar compatibles con trombos. Tronco de la arteria pulmonar de 26 mm de diámetro. Cámaras cardiacas de tamaño conservado, con relación VD/VI < 1. Restantes vasos mediastínicos sin alteraciones. Algunos linfonodos mediastínicos derechos de hasta 11 mm. No se observa colecciones mediastínicas. Leve a moderado neumotórax izquierdo. Tubo de drenaje pleural que ingresa por el aspecto inferolateral del hemitórax izquierdo, con su extremo distal en la región posteromedial del tercio superior del espacio pleural. Mínimo neumomediastino izquierdo y moderado enfisema de partes blandas de la pared toracoabdominal izquierda. Leve derrame pleural izquierdo y laminar a derecha. Cambios postquirúrgicos en relación al hemidiafragma izquierdo. Árbol traqueo-bronquial principal permeable. Atelectasia de los segmentos basales de ambos lóbulos inferiores. Opacidades en vidrio esmerilado periféricas apicales izquierdas. No se identifica nódulos sospechosos. Esqueleto torácico sin lesiones.

Impresión:
Examen sin evidencias de tromboembolismo pulmonar. Leve neumotórax izquierdo. Mínimo neumomediastino y moderado enfisema de las partes blandas del hemitórax izquierdo. Derrame pleural leve izquierdo y laminar derecho. Atelectasias bibasales. Opacidades en vidrio esmerilado apicales izquierdas, que pueden ser de origen inflamatorio o hemorrágico.